Hallazgos: Estudio limitado por falta de insuflación y artefacto de movimiento del paciente. Tráquea y bronquios principales permeables, de calibre normal. Derrame pleural bilateral severo a derecha y moderado a izquierda que determinan atelectasias pasivas de los segmentos basales del lóbulo inferiores y de los segmentos posteriores de lóbulos superiores. No observo nódulos ni neumotórax. No se observa linfonodos mediastínicos mayores de 10 mm. Corazón de tamaño aumentado, con leve derrame pericárdico. Calcificaciones de vasos coronarios. Tronco de la arteria pulmonar de 32 mm. Aorta de calibre normal, con extensa ateromatosis. Cambios degenerativos de columna dorsal.
Impresión: Derrame pleural bilateral severo a derecha y moderado izquierda. Cardiomegalia. Leve derrame pericárdico. Dilatación del tronco arteria pulmonar. Ateromatosis aortocoronaria.